HALLAZGOS:
Árbol tráqueo-bronquial principal permeable. Grandes vasos mediastínicos de trayecto y calibre normales. Placas calcificadas en las paredes aorticas y arterias coronarias. Pulmones bien insuflados, sin sombras de condensación ni nódulos. No se observa derrame pleural. No se observa linfonodos mediastínicos aumentados de tamaño. Corazón de tamaño normal. Nódulo de 2 cm en el lobulo tiroideo izquierdo.

IMPRESIÓN:
Ateromatosis calcica aortica y coronaria. Nodulo tiroídeo izquierdo.